ANTECEDENTES:
Neoplasia gástrica. Etapificación.

HALLAZGOS:
Vía aérea permeable. Engrosamiento paredes bronquiales bilateral. Ascenso del hemidiafragma derecho y bandas atelectásicas basales. También se observa bandas atelectásicas en la língula y medial en el lóbulo inferior izquierdo. No se observan focos de condensación. Nódulo de 4 mm en el lóbulo superior derecho, adyacente a un bronquio (imagen 76). Mínima cantidad de líquido pleural derecho. Aorta de trayecto y calibre conservado. Arteria pulmonar de calibre normal. Corazón de tamaño normal. Linfonodos hiliares y mediastínicos de tamaño normal. Adenopatías retrocrurales de hasta 13 mm en el eje menor. Pequeño foco esclerosis ósea en T7. Nódulo tiroideo derecho de 7 mm

IMPRESIÓN:
Pequeño nódulo pulmonar superior derecho inespecífico. Atelectasias basales y mínimo derrame pleural derecho. Adenopatías retrocrurales.